TC DE TÓRAX
DESCRIPCIÓN DE HALLAZGOS: El tronco de la arteria pulmonar es de calibre normal, mide 23 mm. Aorta torácica de trayecto y calibre conservado, no se observa ateromatosis cálcica en la aorta torácica ni en vasos supra-aórticos. El nacimiento de arterias coronarias es normal, acentuada ateromatosis cálcica de las arterias coronarias. Corazón de tamaño normal. No se observa adenopatías hiliares o mediastínicas. Tráquea y bronquios permeables. Parénquima pulmonar sin focos de condensación ni nódulos sospechosos. Atelectasia subsegmentaria basal derecha. Superficies pleurales y pericardio sin alteraciones. No se observa lesiones óseas traumáticas ni destructivas en el esqueleto visualizado.
IMPRESIÓN: Acentuada ateromatosis cálcica de las arterias coronarias.